Descripción de hallazgos: Vía aérea principal permeable. No se observan imágenes de condensación. No se observa derrame pleural ni neumotórax. Grandes vasos mediastínicos de calibre normal. Corazón de tamaño conservado. Linfonodos mediastínicos de tamaño normal.
Impresión diagnóstica: Examen sin evidencias de diseminación intratorácica de enfermedad de base.